Informe de TC de tórax
Descripción de hallazgos: Vía aérea principal permeable. No se observan imágenes de condensación. Persiste nódulo en vidrio esmerilado de 5 mm en el segmento posterior del lóbulo superior derecho y dos nódulos sólidos de 6 mm subpleural en el segmento basal posterior del lóbulo inferior y de 3 mm en el segmento apical del lóbulo superior a derecha, sin variaciones de tamaño respecto a examen previo. Escasas imágenes de enfisema paraseptal en el lóbulo superior derecho. No se observa derrame pleural ni neumotórax. Grandes vasos mediastínicos de calibre y trayecto conservados. Corazón de tamaño normal. Linfonodos mediastínicos de tamaño normal. Numerosas imágenes focales hepáticas hipodensas de aspecto quístico, sin cambios. Nódulo sólido suprarrenal izquierdo de 8 mm sin variaciones. Reservorio de quimioterapia en pared torácica anterior derecha con catéter con extremo insinuado en vena cava superior.
Impresión: Nódulo en vidrio esmerilado en el lóbulo superior derecho y nódulos sólidos pulmonares, estables en tamaño. Resto del estudio sin variaciones significativas.